Informe de TC de tórax

Hallazgos:
Árbol traqueo-bronquial principal permeable. Pequeño traqueocele en su tercio superior. No se observan imágenes de condensación. Persisten nódulo de 2 mm en el segmento superior del lóbulo inferior derecho (Imagen 142) y otro de nódulo de 2 mm en el segmento basal lateral lóbulo inferior izquierdo (imagen 243), ambos sin cambios. No se observa nuevos nódulos. Bandas atelectásicas en segmento medial de lóbulo medio, con dilatación bronquial asociada, sin cambios. Superficies pleurales y pericardio sin alteraciones. Grandes vasos mediastínicos de trayecto y calibre normales. Corazón de tamaño normal. No se observa linfonodos mediastínicos aumentados de tamaño. Leve espondilosis dorsal. No se observa lesiones infiltrativas.

Impresión:
Pequeños nódulos pulmonares bilaterales, sin cambios.